Informe de TC de tórax
Descripción de hallazgos: Tráquea, vía aérea central permeables de calibre normal. Pulmones adecuadamente insuflados. Escasas imágenes de impactación mucosa bronquial, atelectasias planas en el lóbulo medio y língula. No observo derrame pleural ni pericárdico. La aorta torácica es de calibre conservado, se identifica el origen de ambas arterias bronquiales. La bronquial derecha desde la pared lateral derecha de la aorta descendente, moderadamente prominente con un calibre de aproximadamente 2 mm, mientras la bronquial izquierda nace aproximadamente 1 cm más cefálico - anterior, y tiene menor calibre (alrededor de 1,5 mm). No observo evidencias de vasos colaterales transpleurales.
Impresión: Pequeñas atelectasias del lóbulo medio - língula. Arterias bronquiales prominentes especialmente la derecha.